TC DE TÓRAX
DESCRIPCIÓN DE HALLAZGOS: Árbol tráqueo-bronquial principal permeable. Como variante anatómica el bronquio para el segmento posterior del LSD nace del bronquio intermedio. Grandes vasos mediastínicos de trayecto y calibre normal. Pulmones bien insuflados, sin imágenes de condensación ni nódulos. No se observa derrame pleural. No se observa linfonodos mediastínicos aumentados de tamaño. Corazón de tamaño normal.
IMPRESIÓN DIAGNÓSTICA: Examen sin hallazgos patológicos.